Tomografía computada de tórax
Descripción de hallazgos: Traquea y bronquios permeables, sin variaciones. En el lóbulo superior derecho persiste condensación que compromete gran parte de este lóbulo y el segmento superior del lóbulo inferior derecho sin variaciones significativas, que se asocia a compromiso de la pared torácica. Enfisema pulmonar sin variaciones. El nódulo en el segmento ápico posterior del lóbulo superior izquierdo permanece sin cambios, mide 19 mm. No han aparecido otros nódulos. Leve disminución del derrame pericárdico. Disminución del derrame pleural izquierdo. Grandes vasos y corazón sin cambios.
Impresión: Compromiso pulmonar del lóbulo superior derecho sin variaciones. Nódulo izquierdo del lóbulo superior también sin cambios. Leve disminución del derrame pericárdico. Disminución del derrame pleural izquierdo.